Hallazgos:
Vía aérea central permeable. Parénquima pulmonar de volumen y arquitectura conservados. Numerosos nódulos pulmonares sólidos de distribución al azar, y predominio lóbulos inferiores, a modo de ejemplo un nódulo de 7 mm en lóbulo inferior derecho (imagen 280 SE 3), compatibles con localizaciones secundarias. No observo signos de linfangitis. Aorta torácica elongada y tortuosa, con calcificación leve del arco. Como variante hay origen independiente de la vertebral izquierda de arco aórtico. No hay derrame ni engrosamiento de la pleura, pericardio. No se aprecia lesión ósea destructiva.

Impresión diagnóstica:
Numerosos nódulos pulmonares compatibles con localizaciones secundarias.